Descripción de hallazgos: Vía aérea principal permeable. No se observa focos de condensación. El nódulo pulmonar cavitado del lóbulo superior derecho previamente descrito ha aumentado levemente de tamaño a 21 mm (medía 17 mm). El resto del parénquima pulmonar no muestra cambios significativos. No se observa derrame pleural. Grandes vasos del mediastino sin variaciones. La imagen nodular adyacente al velo posterior de la válvula mitral, actualmente corresponde a una imagen aplanada, con realce tras la administración del medio de contraste, que mide aproximadamente 15 mm en su eje longitudinal. Ha aparecido una imagen nodular de similares características en el velo anterior de la válvula, de 5 mm. Leve derrame pericárdico. Resto del estudio sin cambios significativos.
Impresión: Nódulo pulmonar cavitado en el lóbulo superior derecho de leve mayor tamaño que en examen previo, lo que podría estar dado por mejor expansión pulmonar en este estudio. Leve derrame pericárdico. Disminución de tamaño de la imagen nodular del velo posterior de la válvula mitral y aparición de un nódulo en su velo anterior, que pudieran corresponder a vegetaciones o pequeños trombos. Resto del examen sin variaciones significativas.